Informe de TC de tórax

Descripción de hallazgos:
Árbol traqueo-bronquial principal permeable. Bronquiectasias cilíndricas en segmento medial del lóbulo medio y segmento lingular inferior. Pulmones adecuadamente insuflados, sin imágenes de condensación. Pequeñas opacidades nodulares descritas previamente sin cambios. Superficies pleurales y pericardio sin alteraciones. Corazón de tamaño normal. Grandes vasos mediastínicos de trayecto y calibre normales. No se observan linfonodos mediastínicos aumentados de tamaño. Reservorio de quimioterapia con extremo distal del catéter en vena cava superior. Se ha hecho evidente un compromiso esclerótico parcheado en columna dorsal, esternón, pared costal y algunas lesiones en la cintura escapular, compatibles con metástasis. Pequeños nódulos tiroideos.

Impresión:
Metástasis óseas. Bronquiectasias aisladas en el LM y língula.